Hallazgos: Examen técnicamente adecuado, con buena opacificación de la arteria pulmonar y sus ramas. Han disminuido en tamaño y número los defectos de llene en la circulación pulmonar, persistiendo en bifurcación de la arteria pulmonar derecha, sin extensión a ramas segmentarias y en una rama segmentaria del LSI. Aorta y Tronco de la arteria pulmonar de calibre normal (24 mm). Corazón de tamaño normal, con relación VD/VI < 1. Mínimo derrame pericárdico. No se observa adenopatías mediastínicas. Derrame pleural bilateral de similar cuantía, laminar a derecha y leve a izquierda, con atelectasia pasiva de lóbulos inferiores, mayor a izquierda. Atelectasias subsegmentarias bibasales, sin cambios. Resto del examen sin variaciones significativas.
Impresión: TEP previo. Disminución de los trombos en la circulación pulmonar. Derrame pleural bilateral de similar respecto a examen previo. Atelectasias bibasales.